Tomografía computada de tórax
Hallazgos: Tráquea y bronquios principales permeables, de calibre normal. Opacidad en vidrio esmerilado, mal definida en segmento basal posterior del lóbulo inferior derecho (imagen 224), de aproximadamente 16 mm, no presente en estudio previo. Trazas de enfisema centrolobulillar. . No se observa linfonodos mediastínicos mayores de 10 mm. Corazón de tamaño normal. Ateromatosis aórtica parcialmente calcificada, en aorta descendente se observa placa con imagen sugerente de ulceración. Grandes vasos mediastínicos de trayecto y calibre normal. Se observan lesiones escleróticas en cuerpos vertebrales T9-11-12, esternón y en 4º arco costal anterior derecho y 5-6º izquierdos, no presentes en estudio previo. Cambios degenerativos de columna vertebral.
Impresión diagnóstica: Lesiones escleróticas que pueden corresponder a metástasis de primario conocido. Opacidad en vidrio esmerilado del lóbulo inferior derecho, de probable origen inflamatorio-infeccioso. Trazas de enfisema centrilobulillar. Ateromatosis aórtica.